Descripción de hallazgos:
Adecuada opacificación de la arteria pulmonar y sus ramas. Dilatación y defectos de llene centrales endoluminales en las ramas subsegmentarias posterior del lóbulo superior derecho, superior del lóbulo inferior derecho y anterior del lóbulo superior izquierdo compatibles con trombos. Arteria pulmonar a nivel de la bifurcación de calibre normal. Cámaras cardíacas de tamaño normal con adecuada relación VD-VI menor a 1, sin desviación septal. Aorta torácica de calibre conservado, con algunas pequeñas placas de ateroma calcificada en arco aórtico. Arbol tráqueo bronquial permeable. No se observa imágenes de condensación. No se observa derrame pleural ni neumotórax. No se observa derrame pericárdico. Linfonodos mediastínicos de tamaño normal.

Impresión diagnóstica:
Tromboembolismo pulmonar subsegmentario bilateral de aspecto agudo sin signos de sobrecarga ventricular derecha. Ateromatosis cálcica de la aorta.